TC de tórax

Hallazgos:
Árbol tráqueo bronquial principal permeable. Grandes vasos mediastínicos de trayecto y calibre normal. Pulmones adecuadamente insuflados sin imágenes de condensación. Nódulo pulmonar sólido de 3 mm en el segmento ápico posterior del lóbulo superior izquierdo. Nódulo pulmonar solido de 3 mm en el segmento superior del lóbulo inferior izquierdo. No se observan linfonodos mediastínicos aumentados de tamaño. No se observa derrame pleural ni neumotórax. Corazón de tamaño normal. No se observa derrame pericárdico. En ventana ósea no se identifican lesiones líticas evidentes.

Impresión:
Pequeños nódulos pulmonares de naturaleza indeterminada.